HALLAZGOS:
Masa centrada en el mediastino medio en relación a los vasos supra aórticos que mide 96 x 58 x 74 mm en sus ejes transverso, anteroposterior y cefalocaudal respectivamente, de bordes bien definidos, heterogenea y con realce heterogéneo tras la administración de medio de contraste. Se extiende por el espacio carotideo izquierdo llegando a la región cervical, envuelve y desplaza los vasos supraaórticos sin determinar estenosis y provoca un importante desplazamiento de la tráquea, del esófago superior-medio y de la glándula tiroides hacia la derecha. Se observa otra masa centrada en la región retrocrural derecha que mide 99 x 98 x 142 mm en los ejes transverso, anteroposterior y cefalocaudal respectivamente, de similares características descritas previamente y de leve mayor tamaño que en examen previo. La masa determina desplazamiento del esófago hacia la izquierda y del corazón hacia anterior, determinando compresión de la vena cava y vena pulmonar inferior derecha. No se evidencia infiltración de estructuras mediastínicas. No se observa focos de condensación ni nódulos sospechosos. Bandas atelectásicas en lóbulos inferiores. Derrame pleural laminar derecho. Corazón de tamaño normal. Pericardio sin alteraciones. Grandes vasos mediastínicos de calibre conservados. Adenopatía paracardíaca izquierda de 21 mm y adenopatías axilares bilaterales de hasta 17 mm. Masa infraclavicular derecha de 37 mm. que posiblemente corresponde a una adenopatía En el esqueleto torácico no se observan lesiones óseas destructivas. Nódulos tiroideos hipodensos bilaterales el mayor a derecha de 17 mm. Reservorio de quimioterapia pectoral izquierdo con extremo distal de catéter en vena cava superior.

IMPRESIÓN DIAGNÓSTICA:
Masas mediastínica media en relación a vasos supraaorticos y otra retrocrural, esta ultima de leve mayor tamaño en examen previo, de aspecto neoplásicas que determinan desplazamiento de estructuras mediastínicas, sin evidente infiltración. Adenopatías axilares bilaterales y paracardíaca izquierda. Derrame pleural laminar derecho.